TOMOGRAFÍA COMPUTADA DE TÓRAX

DESCRIPCIÓN DE HALLAZGOS:
Árbol tráqueo-bronquial principal permeable. Grandes vasos mediastínicos de trayecto y calibre normal. Persisten algunas tenues zonas de atenuación en vidrio esmerilado en ambos pulmones, sin variaciones con respecto a ultimo control. No se observa focos de condensación. No se observa derrame pleural. No se observa linfonodos mediastínicos aumentados de tamaño. Corazón de tamaño normal.

IMPRESIÓN DIAGNÓSTICA:
Control de aspergillosis pulmonar, con resolución de los focos de condensación.